INFORME DE TC DE TÓRAX

DESCRIPCIÓN DE HALLAZGOS:
Árbol tráqueo bronquial principal permeable. Bronquiectasias cilindricas en el LSD. Múltiples nódulos pulmonares sólidos, bilaterales, la mayoría alargados, de entre 3 y 8 mm de aspecto indeterminado. Nódulo en el segmento apical del lóbulo superior derecho de 11 mm. con densidad adiposa compatible con hamartoma. No se observan focos de condensación. Pequeñas imágenes quísticas muy aisladas de hasta 6 mm en el segmento posterior del lóbulo superior derecho. No se observa derrame pleural ni pericárdico. Vasos mediastínicos de calibre, permeables. Adenopatías mediastínicas para traqueales y en ventana aorto pulmonar de hasta 11mm. no confluentes. Escasas placas ateromatosas cálcicas para aórtica.

IMPRESIÓN DIAGNÓSTICA:
Múltiples nódulos pulmonares indeterminados. Ateromatosis aórtica. Adenopatías mediastínicas.